Informe de TC de tórax

Hallazgos:
No observo lesiones sugerentes de recidiva a nivel del muñón bronquial del lobulo superior izquierdo. No observo linfonodos mediastínicos aumentados de tamaño. El nódulo con atenuación en vidrio esmerilado del segmento posterior del lóbulo superior derecho no presenta cambios con respecto a TAC previo (mide 10 mm de diámetro aproximadamente). Persiste también una pequeña formación quistica de finas paredes en el segmento anterior del lóbulo superior derecho sin variaciones. Nódulo calcificado de 4 mm de diámetro en el segmento anterior del lobulo superior. Nódulo de 2 mm de diámetro en el segmento posterior del lobulo superior derecho sin cambios con respecto a exámenes previos. Corazón de tamaño normal. No observo derrame pericárdico. No observo derrame pleural.

Impresión diagnóstica:
Nódulo en vidrio esmerilado del lobulo superior derecho sin cambios.